Descripción de hallazgos:
Adecuada opacificación de la arteria pulmonar y sus ramas, no identificando trombos. Tronco arterial pulmonar mide 26 mm. Dilatación aneurismática de la aorta ascendente, arco aórtico y aorta descendente, alcanzando diámetro máximo a nivel de la aorta ascendente de 43 mm. Múltiples placas parietales calcificadas. Restantes grandes vasos mediastínicos de calibre conservado. Prótesis vascular, con origen en la arteria subclavia derecha, que cursa por la pared torácica derecha. Cardiomegalia, principalmente a expensas de cavidades izquierdas. Ateromatosis calcificada de vasos coronarios. Marcapasos en región pectoral izquierda, con dos electrodos continuos, con extremos en atrio y ventrículo derechos respectivamente. Leve derrame pericárdico. Calcificación del anillo mitral. Adenopatías mediastínicas de 11 mm. Adenopatías cervicales inferiores de hasta 18 mm. Vía aérea central permeable. Engrosamiento septal liso y del intersticio axial sociado a áreas parcheadas con atenuación en vidrio esmerilado de predominio bibasal. No se identifica nódulos sospechosos o focos de condensación Moderado derrame pleural bilateral, de mayor magnitud a izquierda, sin signos de complicación. Sin lesiones de carácter agresivo.

Impresión:
Examen sin evidencia de tromboembolismo pulmonar. Signos de edema pulmonar. Moderado derrame pleural bilateral. Dilatación aneurismática de la aorta torácica. Ateromatosis calcificada aórtica y de vasos coronarios. Cardiomegalia. Leve derrame pericárdico. Adenopatías cervicales inferiores y mediastínicas.